Tomografía computada de tórax
Hallazgos: En el parénquima persisten los pequeños nódulos visualizados en examen previo, sin cambios. No se han agregado otros nódulos. No se observan focos de condensación. Superficies pleurales normales. Grandes vasos de configuración y calibre normal. Corazón de tamaño normal. Linfonodos mediastínicos sin alteraciones.
Impresión diagnóstica: Nódulos pulmonares bilaterales sin cambios al comparar con estudio previo.